Tomografía computada de tórax

Hallazgos:
Examen técnicamente adecuado, con buena opacificación de la arteria pulmonar, sus ramas y la aorta toracica. No se observan defectos de llene endovasculares en el árbol arterial pulmonar compatibles con trombos. Tronco de la arteria pulmonar de 25 mm de diámetro. Relación VD/VI < 1. Ambos valores en rango normal. Grandes vasos mediastínicos sin alteraciones. Aorta torácica de calibre normal y sin alteraciones parietales. Linfonodos mediastínicos de tamaño normal. Corazón de tamaño normal. Pericardio sin alteraciones. Derrame pleural laminar bilateral. Árbol traqueo-bronquial principal permeable. Atelectasias subsegmentarias bibasales de predominio a izquierda. Foco de condensación basal izquierdo. Esqueleto torácico sin lesiones. Esplenomegalia y hematoma periesplénico ya visualizados en exámenes previos.

Impresión diagnóstica:
Examen negativo para tromboembolismo pulmonar. Atelectasias subsegmentarias bibasales de predominio a izquierda. Derrame pleural laminar bilateral.